HALLAZGOS:
Vía aérea principal permeable. No se observa imágenes de condensación ni nódulos pulmonares mayores de 4 mm. Derrame pleural laminar izquierdo. Ha aparecido un pequeño nódulo de 2 mm subpleural basal posterior izquierdo, inespecífico. Corazón de tamaño normal. Pericardio sin alteraciones. Granes vasos mediastínicos de calibre conservado. Arteria vertebral izquierda nace del arco aórtico, como variante anatómica. Placa de ateroma calcificada en arteria coronaria izquierda. Linfonodos retropectorales bilateral de hasta 10 mm, sin embargo, en estudio previo medían hasta 5 mm. Nódulo tiroideo derecho. Esqueleto torácico sin lesiones infiltrativas evidentes. Catéter central derecho con extremo distal en vena cava superior.

IMPRESIÓN:
Remisión de alteraciones pulmonares presentes en examen previo. Derrame pleural laminar izquierdo. Pequeñas adenopatías retropectorales. Ateromatosis coronaria.